TOMOGRAFÍA COMPUTADA DE TÓRAX

HALLAZGOS:
Tronco de la arteria pulmonar adecuadamente contrastado y permeable, mide aprox 29 mm. No se observan defectos de llene sugerentes de trombos en sus ramas principales ni segmentarias. Corazón de tamaño normal. La relación ventrículo derecho/izquierdo es menor a uno. No se observan trombos intracavitarios. Árbol traqueobronquial principal permeable. Grandes vasos mediastínicos de trayecto y calibre normal. Pulmones bien insuflados, sin sombras de condensación ni nódulos. Finas imágenes lineales de aspecto residual en el lobulo inferior derecho y en el vértice del lobulo superior izquierdo. No se observa derrame pleural. No se observa linfonodos mediastínicos aumentados de tamaño.

IMPRESIÓN DIAGNÓSTICA:
Examen negativo para tromboembolismo pulmonar.